TC de tórax
Hallazgos: Árbol traqueo-bronquial principal permeable. No se observan focos de condensación. Algunos nódulos pulmonares de entre 2 y 3 mm, calcificados. Han permanecido sin cambios desde agosto de 2019. No han aparecido nódulos sospechosos. Superficies pleurales y pericardio sin alteraciones. Corazón de tamaño normal. Grandes vasos mediastínicos de trayectos y calibres conservados. No se observan adenopatías mediastínicas, hiliares ni axilares. Espondilosis cervico dorsal. No se observan lesiones óseas destructivas. Reservorio de quimioterapia pectoral derecho con extremo distal del catéter en vena cava superior.
Impresión: Examen sin evidencias de diseminación torácica.